Informe de TC de tórax
Descripción de hallazgos: Árbol traqueo-bronquial principal permeable. Leve ascenso diafragmático izquierdo. Leve derrame pleural bilateral, mayor a derecha, no presente en examen previo. Atelectasias bibasales. No se observa imágenes de condensación ni nódulos. Corazón de tamaño normal. Pericardio sin alteraciones. No hay representación de la vena yugular interna derecha, ¿trombosis crónica?. Restantes vasos mediastínicos de trayecto y calibre normales. No se observa linfonodos mediastínicos aumentados de tamaño. Esqueleto torácico sin lesiones traumáticas ni infiltrativas evidentes. Esofagostomía cervical inferior izquierda.
Impresión diagnóstica: Leve derrame pleural bilateral. Atelectasias bibasales.